DESCRIPCIÓN DE HALLAZGOS:
Árbol tráqueo-bronquial principal permeable. Grandes vasos mediastínicos de trayecto y calibre normal. Pulmones bien insuflados, sin imágenes de condensación ni nódulos. No se observa derrame pleural. No se observa linfonodos mediastínicos aumentados de tamaño. Pequeño linfonodo epipericárdico, menor a 5 mm. Corazón de tamaño normal.

IMPRESIÓN:
Examen sin hallazgos patológicos.